Hallazgos:
Examen técnicamente adecuado, con buena opacificación de la arteria pulmonar y sus ramas. No se observan defectos de llene en el árbol arterial pulmonar compatibles con trombos. Tronco de la arteria pulmonar de 30 mm de diámetro, sin cambios. Cámaras cardiacas de tamaño conservado, con relación VD/VI < 1. Resto de grandes vasos mediastínicos sin variaciones. Ateromatosis calcificada de aorta y troncos supraaorticos. No se observan linfonodos mediastínicos aumentados de tamaño. Engrosamiento pleural derecho de aspecto secuelar y leve derrame pleural izquierdo, sin cambios. Árbol traqueo-bronquial principal permeable con secreciones en tráquea y bronquios segmentarios para el LM y segmentos basales posteriores. Engrosamiento difuso de las paredes bronquiales. Fenómenos atelectásicos en LM, y LID, sin cambios. Leve a moderado enfisema paraseptal y centrolobulillar sin variaciones. No se observan imágenes de condensación ni nódulos sospechosos. Aneurisma de aorta infrarrenal de 35 mm de diámetro, sin signos de complicación. Atrofia renal izquierda. Quistes renales bilaterales, el de mayor tamaño a izquierda de 69 mm.

Impresión:
Examen sin evidencias de tromboembolismo pulmonar. Aneurisma aórtico abdominal. Atrofia renal izquierda. Resto sin cambios respecto a examen previo.